INFORME DE TC DE TÓRAX
DESCRIPCIÓN DE HALLAZGOS: Tráquea y vía aérea central permeable de calibre normal. Bandas parenquimatosas retráctiles en el lóbulo medio con aspecto de cicatrices pulmonares, y pequeño foco de condensación periférico basal anterior del lóbulo inferior derecho, con leve retracción de tejidos vecinos. Nódulo pulmonar mal delimitado de 7 mm en el segmento basal posterior del lóbulo inferior derecho. Nódulo en vidrio esmerilado de 5 mm basal posterior del lóbulo inferior izquierdo. No hay evidencia de derrame pleural ni pericárdico. La aorta y la arteria pulmonar son de calibre normal. Hay cambios post quirúrgicos consistentes en una lámina de líquido, en el mediastino anterior, también se observa un nódulo sólido por encima del tronco de la arteria pulmonar que mide 8 x 10 mm y capta contraste, y linfonodos regionales de tamaño normal. No hay adenopatías mediastínicas hiliares ni supraclaviculares. Foco esclerótico con aspecto de un foco de enostosis en el manubrio esternal en su mitad derecha. Cortes abdominales muestran un quiste hepático simple.
IMPRESIÓN: Nódulo sólido en mediastino anterior, dentro de los diagnósticos diferenciales plantea adenopatía v/s recidiva. Cicatrices parenquimatosas en el lóbulo medio. Nódulos pulmonares en ambos lóbulos inferiores que pudiera ser de origen inflamatorio, se sugiere controlar.